Hallazgos: Bronquiectasias que se ubican principalmente el lóbulo medio y língula, algunas en los lóbulos superiores e inferiores, la mayoría de ellas cilíndricas y varicosas. Se asocian a engrosamiento bronquial, imágenes de impactación mucosa de la vía aérea, densidades peribronquiales en vidrio esmerilado hacia anterior y condensación en la língula y el lóbulo medio. Grandes vasos mediastínicos de trayecto y calibre normal. Aterosclerosis aórtica. No se observan imágenes de condensación ni nódulos sospechosos. No se observa derrame pleural. Linfonodos mediastínicos levemente aumentados de tamaño. Corazón de tamaño normal.
Impresión diagnóstica: Bronquiectasias bilaterales asociado a impactación mucosa y algunos cambios inflamatorios de la vía aérea y peribronquial. Leve condensación en la língula y lóbulo medio. En el diagnóstico etiológico se sugiere considerar micobacteria atípica.